Hallazgos:
Tráquea y bronquios permeables y de calibre normal. Focos de aumento de densidad en vidrio esmerilado escasos en el parénquima pulmonar con formaciones quísticas de pared fina que se distribuyen en ambos pulmones aunque principalmente en el segmento superior del lóbulo inferior izquierdo donde se observa un conjunto de estos quistes, el mayor de ellos de 15 mm. En el resto del parénquima se observa engrosamiento septal, tenues opacidades nodulares y leve reticulado periférico. Linfonodo en la cisura mayor a izquierda. La aorta ascendente mide 25 mm. y la descendente 20 mm. La arteria pulmonar principal mide 26 mm. Corazón de tamaño normal. Leve derrame pericárdico. Linfonodos mediastínicos e hiliares levemente aumentados de tamaño en forma simétrica.

Impresión:
Las alteraciones visibles en el parénquima pulmonar son compatibles con una infección por Pneumocystis Jiroveci. Adenopatías mediastínicas e hiliares. Leve derrame pericárdico.